Tomografía computada de tórax

Hallazgos:
Vía aérea principal permeable. No se observa focos de condensación. Nódulo pulmonar en vidrio esmerilado en el segmento apical del lóbulo superior derecho, periférico, de 8 mm. Mínimos cambios fibróticos en el aspecto anterior del lóbulo superior derecho, posiblemente post actínicos. No se observa derrame pleural, superficie pleural lisa. Grandes vasos mediastínicos permeables y de calibre normal. Corazón de tamaño normal. No se observa adenopatías mediastínicas, hiliares o axilares. No se observa lesiones óseas infiltrativas. Discreta disminución de altura anterior del cuerpo vertebral T8.

Impresión:
Nódulo en vidrio esmerilado lóbulo superior derecho, de naturaleza indeterminada. Se sugiere controlar en 6 a 12 meses.